TC de tórax

Descripción de hallazgos:
Tráquea y bronquios principales permeables. Parénquimas pulmonares sin focos de condensación. Pequeña atelectasia subsegmentarias en la língula. Escasos quistes pulmonares a derecha. En el lóbulo superior derecho se identifican dos nódulos menores a 4 mm (Imagen 58 e Imagen 104). Otros dos nódulos menores a 4 mm en el lóbulo superior izquierdo (Imagen 104 e Imagen 121). Pleura y pericardio sin alteraciones. Corazón de tamaño aumentado. Grandes vasos mediastínicos de calibre y trayecto normales. Ateromatosis de aorta, coronarias y ramas supra aórticas. Linfonodos mediastínicos e hiliares de tamaño normal. Fracturas parcialmente consolidadas de los arcos anteriores tercero y cuarto y del arco póstero lateral de la quinta costilla derecha.

Impresión diagnóstica:
Nódulos pulmonares bilaterales, menores a 4 mm, de naturaleza indeterminada. Ateromatosis aorto coronaria y de ramas supra aórticas. Fracturas costales a derecha. Cardiomegalia.